INFORME DE TC DE TÓRAX

DESCRIPCIÓN DE HALLAZGOS:
Vía aérea principal permeable. No se observa focos de condensación. Persiste pequeño nódulo pulmonar sólido en el segmento basal posterior del lóbulo inferior derecho de 3 mm, sin cambios. No han aparecido otros nódulos. No se observa derrame pleural. Grandes vasos mediastínicos permeables y de calibre normal. Corazón de tamaño normal. No se observa derrame pericárdico. No se observa linfonodos mayores de 10 mm. Nódulos tiroideos bilaterales. Reservorio en región pectoral derecha, con extremo distal de catéter en vena cava superior. Esqueleto torácico sin lesiones destructivas.

IMPRESIÓN:
Pequeño nódulo pulmonar basal derecho de naturaleza indeterminada, sin cambios. Nódulos tiroideos bilaterales.